TOMOGRAFÍA COMPUTADA DE TÓRAX

HALLAZGOS:
Examen sin evidencia de metástasis torácica. Signos de enfermedad pulmonar intersticial inicial.